TOMOGRAFÍA COMPUTADA DE TÓRAX

HALLAZGOS:
Vía aérea principal permeable. No se observa focos de condensación ni nódulos de carácter sospechoso. Bandas atelectásicas en lóbulos superiores y segmentos basales de los lóbulos inferiores. Pequeño quiste aéreo de pared fina en lóbulo inferior derecho, inespecífico. Nódulos hipodensos tiroideos bilaterales. Grandes vasos mediastínicos permeables y de calibre normal. Pequeñas calcificaciones en los velos de la válvula aórtica y de la pared de la aorta. Corazón de tamaño normal. No se observa derrame pericárdico. Calcificaciones en arterias coronarias. No se observa derrame pleural. No se identificaron adenopatías ni lesiones óseas de carácter agresivo. Linfonodos calcificados en el hilio del lóbulo inferior derecho.

IMPRESIÓN:
Sin evidencia de neumonía. Ateromatosis aortocoronaria. Nódulos tiroideos.